Tomografía computada de tórax

Hallazgos:
Adecuado contraste de arteria pulmonar y ramas segmentarias. No se observan defectos de llene sugerentes de trombos. Arteria pulmonar aumentada de calibre, mide 32 mm a nivel del tronco. Corazón de tamaño normal, sin desviación de septo y con relación VD/VI menor a 1. Aumento de grosor de las paredes del ventrículo izquierdo, mide 18 mm a nivel septal, sin cambios. Electrodos de marcapasos en aurícula y ventrículo derechos. Calcificaciones en arterias coronarias. Mínimo derrame pericárdico. Aorta de calibre normal, con placas de ateroma parcialmente calcificadas parietales. A nivel de aorta torácica inferior se observa una placa de mayor grosor de hasta 4 mm y superficie irregular, sin flap de disección ni hematoma intramural. Árbol tráqueo-bronquial principal permeable, con desviación de la tráquea a izquierda, con leve estenosis, determinado por gran nódulo tiroídeo derecho intratoracico, con calcificaciones en su interior, que mide aproximadamente 54 mm, sin cambios. Pulmones sin imágenes de condensación. Bandas atelectásicas bibasales. No se observa derrame pleural. No se observa linfonodos mediastínicos aumentados de tamaño.

Impresión:
Examen sin evidencias de tromboembolismo pulmonar. Aumento de calibre de la arteria pulmonar, que puede estar en el contexto de hipertensión pulmonar. Ateromatosis cálcica de la aorta y coronarias. Hipertrofia ventricular izquierda. Bocio, con gran nódulo tiroideo endotorácico.